TC de tórax
Hallazgos: Examen limitado por artefacto de movimiento respiratorio. Vía aérea principal permeable, con secreciones traqueales y en bronquios principales. No se observa focos de condensación. Atelectasia parcial de los lóbulos inferiores. No se identificaron nódulos de morfología sospechosa ni derrame pleural. Grandes vasos mediastínicos de calibre conservado. Extensas calcificaciones parietales aórticas y en el origen de los troncos supraaórticos. Corazón de tamaño normal. No se observa derrame pericárdico. Calcificación del anillo mitral y de las arterias coronarias. Pequeña hernia hiatal por deslizamiento. No se observaron adenopatías. Catéter central derecho con extremo distal en vena cava superior. Densas calcificaciones mamarias bilaterales. Sin lesiones óseas de carácter agresivo. Fracturas costales derechas de arcos laterales del segundo al octavo, cabalgadas, con algunos fragmentos óseos en las partes blandas adyacentes. Secuela de fracturas costales anteriores a izquierda. Calcificaciones en las partes blandas adyacentes a la articulación glenohumeral derecha. Pequeñas imágenes focales hepáticas hipodensas de aspecto quístico. Imagen densa esplénica, inespecífica.
Impresión diagnóstica: Atelectasias de lóbulos inferiores. Ateromatosis aortocoronaria. Fracturas costales derechas.